Informe de TC de tórax

Descripción de hallazgos:
Arbol traqueo-bronquial principal permeable. Los focos de relleno alveolar bilateral se observan de menor tamaño respecto al estudio previo, con disminución del componente en halo de vidrio esmerilado y cavitación de la mayor de ellas, ubicada a nivel del segmento basal lateral del lóbulo inferior derecho, la que mide 7 mm. Superficies pleurales sin alteraciones, no se evidencia derrame pleural. Derrame pericárdico laminar sin cambios. Corazón de tamaño normal. Grandes vasos mediastínicos de trayecto y calibre normales. No se observa linfonodos mediastínicos aumentados de tamaño. Esqueleto torácico sin lesiones de aspecto agresivo.

Impresión:
Regresión parcial de los focos de focos relleno alveolar respecto al estudio previo, con cavitación del más grande de ellos, concordante con evolución de una infección por hongos. Derrame pericárdico laminar sin cambios.